Hallazgos:
Se obtiene contraste adecuado de arteria pulmonar hasta ramas segmentarias. No se identifica defecto de llene sugerente de trombo. Tronco de la arteria pulmonar de calibre normal. No se observa dilatación de cámaras cardiacas derechas El compromiso pulmonar no ha variado significativamente en la extensión de las lesiones, apareciendo sin embargo discreto aumento de los signos sugerentes de organización, particularmente en los lóbulos inferiores. No se observa derrame pleural.

Impresión:
Sin evidencias de tromboembolia pulmonar. Estabilidad en la extensión del compromiso pulmonar, con mayores signos sugerentes de organización.